Tomografía computada de tórax

Hallazgos:
Tráquea y árbol bronquial principal permeable. No se observan focos de condensación. Nódulo sólido subpleural de 5 mm en el segmento lateral del lóbulo inferior derecho (imagen 186), de aspecto indeterminado. Opacidad en vidrio esmerilado en el receso diafragmático posterior derecho. Pleura normal. Corazón de tamaño normal. Calcificaciones coronarias. No se observa derrame pericárdico. Grandes vasos mediastínicos de calibre y trayecto conservados. El tronco de la arteria pulmonar mide 24 mm. Ateromatosis calcificada del arco aórtico, vasos supra aórticos y aorta descendente. Nódulo tiroídeo con calcificación central. No se observan linfonodos mediastínicos aumentados de tamaño. Discreta incurvación dorsolumbar de convexidad derecha. Espondilosis dorsal. No se observan lesiones óseas de aspecto agresivo. Esplenomegalia.

Impresión:
Pequeño nódulo pulmonar en el lóbulo inferior derecho inespecífico. Ateromatosis aórtica y coronaria. Nódulo tiroideo.